HALLAZGOS: Árbol traqueo-bronquial principal permeable. Pequeños focos de vidrio esmerilado múltiples de morfología nodular, en su mayoría de distribución periférica y en lóbulos superiores. El compromiso pulmonar impresiona menor que en radiografías previas, considerando no ser la misma modalidad imagen. Atelectasia lineal en el segmento basal anteromedial del lóbulo inferior izquierdo. Superficies pleurales y pericardio sin alteraciones. Corazón de tamaño normal. Placas de ateroma calcificadas en las paredes de la aorta, arterias coronarias y arteria subclavia izquierda. Arteria pulmonar mide 29 mm. Linfonodos mediastínicos de tamaño normal. No se observan lesiones de aspecto destructivo en esqueleto torácico. Deformidad con hundimiento de los cartílagos costales inferiores izquierdos.
IMPRESIÓN: Focos de vidrio esmerilado bilaterales, inespecíficos, pudieran ser de origen inflamatorio. Ateromatosis aortocoronaria.